INFORME DE TC DE TÓRAX
HALLAZGOS: En el mediastino superior, adyacente al aspecto anterolateral izquierdo de la tráquea, a nivel la escotadura esternal, se observa un nódulo sólido, que mide aproximadamente 24 x 13 mm, con algunas áreas que realzan tras la administración del medio de contraste y un componente que ocupa el lumen traqueal de aproximadamente 6 mm. Resto de la vía aérea principal permeable. No se observa imágenes de condensación. Tres nódulos pulmonares menores de 4 mm. No se observa derrame pleural ni neumotórax. Grandes vasos mediastínicos de calibre normal. Corazón de tamaño conservado. No se observa linfonodos mediastínicos ni hiliares mayores de 10 mm.
IMPRESIÓN: Nódulo sólido mediastínico superior con extensión traqueal que puede ser de origen neoplásico o cicatricial. Pequeños nódulos pulmonares de naturaleza indeterminada.